Informe de TC de tórax

Hallazgos:
Examen técnicamente adecuado, con buena opacificación de la arteria pulmonar y sus ramas. Se observan defectos de llene en el árbol arterial pulmonar compatibles con trombos, afectando la rama del lóbulo superior derecho y la porción más proximal de todos los segmentos de dicha rama. Tronco de la arteria pulmonar de 30 mm de diámetro. Cámaras cardiacas de tamaño conservado, con relación VD/VI > 1. Grandes vasos mediastínicos sin alteraciones. No se observan linfonodos mediastínicos aumentados de tamaño. Superficies pleurales y pericardio sin alteraciones. Árbol traqueo-bronquial principal permeable. Se aprecian disminución de volumen pulmonar en lóbulos inferiores, secundario a condensación atelectásica de segmentos basales de ambos campos pulmonares. Además se aprecia bandas atelectásicas en el segmento lateral del lóbulo medio, segmento superior del lóbulo inferior izquierdo y segmento inferior de la língula. Esqueleto torácico sin lesiones.

Impresión:
Tromboembolismo pulmonar, que compromete la rama del lóbulo superior derecho, con hipertensión pulmonar y sobrecarga del ventrículo derecho secundaria. Condensaciones atelectásicas de los segmentos antes mencionados.